TC de tórax

Descripción de hallazgos:
Árbol traqueo-bronquial principal permeable. No se observan imágenes de condensación ni nódulos sospechosos. Superficies pleurales y pericardio sin alteraciones. Corazón de tamaño normal. Grandes vasos mediastínicos de trayecto y calibre normales, permeables. Ateromatosis cálcica aórtica y de vasos supra aórticos. Calcificación valvular aórtica. No se observan linfonodos mediastínicos aumentados de tamaño. Cambios degenerativos en columna dorsal.

Impresión:
Sin evidencia de diseminación torácica. Ateromatosis cálcica aórtica de vasos supra aórticos.